DESCRIPCIÓN DE HALLAZGOS:
Tráquea y bronquios principales permeables. Ascenso del hemidiafragma derecho. Condensación y atelectasia completa del lóbulo inferior y parcial del segmento posterior del lóbulo superior a derecha. Atelectasia parcial de los segmentos superior y basal posterior del lóbulo inferior izquierdo. Leve derrame pleural derecho con densidad de líquido asociado a leve neumotórax. En la cara lateral del tercio basal del hemitórax derecho se identifica el ingreso de un drenaje pleural cuyo extremo se ubica en el receso costofrénico póstero-inferior. Corazón de tamaño normal. Grandes vasos mediastínicos de calibre conservado, permeables. Imagen hipodensa periférica en la vena yugular interna derecha, que puede corresponder a pequeño trombo o a artefacto por flujo. El tronco de la arteria pulmonar mide 23 mm. Neumomediastino anterior asociado a discreto aumento de densidad del tejido adiposo y líquido laminar. No se identifican linfonodos mediastínicos aumentados de tamaño. Enfisema de partes blandas en la región supraclavicular y pared torácica derecha. Fractura no desplazada del arco anterior de la 4° costilla derecha. Esternotomía con suturas de alambre indemnes. Clips quirúrgicos en línea media en región torácica y epigástrica.

IMPRESIÓN:
Condensación y atelectasia completa del lóbulo inferior derecho y parcial del lóbulo superior derecho y lóbulo inferior izquierdo, que pudieran estar en contexto de contusión pulmonar. Leve hidroneumotórax derecho. Neumomediastino y cambios de aspecto postquirúrgico en mediastino anterior. Fractura del arco anterior de la 4° costilla derecha.